Tomografía computada de tórax

Hallazgos:
Vía aérea principal permeable. No se observan focos de condensación. Leve enfisema paraseptal en lóbulos superiores. Banda parenquimatosa densa asociada a algunos fenómenos de reacción en el vértice del pulmón izquierdo, de aspecto residual. No se observan nódulos sospechosos. No se observa derrame pleural. Grandes vasos mediastínicos de calibre y trayecto conservados. Corazón de tamaño normal. Linfonodos mediastínicos e hiliares de tamaño normal.

Impresión:
Leve enfisema pulmonar. Cambios cicatriciales apicales pulmonares izquierdos.